TC de tórax
Hallazgos: Árbol tráqueo bronquial principal permeable. Corazón de tamaño normal. No se identifica derrame pericárdico. Aorta y ramas supra aórticas principales de calibre conservado. La arteria pulmonar mide 26mm., Aorta ascendente mide 26mm. Y descendente 22mm. Linfonodos mediastínicos menores de 10 mm. Opacidades pulmonares reticulares asociadas a vidrio esmerilado periférico, bronquiolectasias por tracción, distribuidas en forma difusa, sin panalización, Sin cambios significativos respecto a examen previo. Enfisema centroacinar y para septal apical bilateral. No observo focos de condensación. No observo derrame pleural ni neumotórax.
Impresión: Sin evidencias de neumonía. Enfisema pulmonar y signos de enfermedad intersticial asociada al tabaco.